TC de tórax

Hallazgos:
Se logra adecuado contraste a nivel de arteria pulmonar y ramas segmentarias. Se observan defectos de llene sugerentes de trombos multisegmentarios, a nivel de los segmentos anterior y posterior del LSD, segmento lateral del lóbulo medio, y segmento basal lateral y basal posterior del LID. En el pulmón izquierdo se observan defectos de llene sugerentes de trombos en la língula superior y segmento anterobasal del LII. Arteria pulmonar a nivel de la bifurcación de calibre normal. Cámaras cardiacas de tamaño normal, sin desviación de septo y con relación VD/VI menor a 1. Árbol tráqueo-bronquial principal permeable. Grandes vasos mediastínicos de trayecto y calibre normal. Placas de ateroma calcificado en arco aórtico. Pulmones bien insuflados, sin imágenes de condensación. Nódulo sólido de 9 mm en el segmento posterior del LSD No se observa derrame pleural. No se observa linfonodos mediastínicos aumentados de tamaño.

Impresión diagnóstica:
Tromboembolismo pulmonar segmentario bilateral, sin signos de sobrecarga ventricular. Nódulo pulmonar sólido en el LSD.